Informe de TC de tórax

Hallazgos:
Árbol traqueo-bronquial principal permeable. Escasas secreciones traqueales. Cambios fibrocicatriciales parciales del lóbulo superior derecho, sin variaciones significativas. Persiste foco de condensación peribroncovascular de márgenes irregulares en el segmento superior del lóbulo inferior derecho, asociado a impactaciones mucosas y nódulos satélite, sin variaciones. No han aparecido nuevos nódulos ni focos de condensación. Moderado enfisema pulmonar centroacinar. No se observa derrame pleural. Cisura accesoria en el lóbulo inferior derecho, como variante anatómica. Corazón de tamaño normal. Persiste mínimo derrame pericárdico. Grandes vasos mediastínicos permeables. Ateromatosis aórtica y de troncos supraaórticos, placas no calcificadas de superficie irregular en el arco aórtico y en el origen de la arteria subclavia izquierda. No se observa linfonodos aumentados de tamaño. No se observa lesiones óseas traumáticas ni destructivas. Reservorio de quimioterapia subcutáneo pectoral derecho, con extremo de catéter en vena cava superior Nódulos tiroideos izquierdos hipodensos, sin cambios. Lesión deltoidea izquierda de estirpe lipomatosa, posiblemente lipoma.

Impresión:
Examen sin cambios significativos.